Tomografía computada de tórax
Hallazgos: Árbol tráqueo-bronquial principal permeable. Estructuras vasculares mediastínicas sin alteraciones. No se observa linfonodos mediastínicos aumentados de tamaño. Los pequeños nódulos pulmonares bilaterales, no han experimentado cambios con respecto a TAC previo. No se han sumado nuevos nodulos pulmonares, Cámaras cardíacas de tamaño normal. Catéter de quimioterapia con su extremo distal en vena cava superior.
Impresión: Control de nódulos pulmonares, estables en tamaño.